Informe de TC de tórax

Hallazgos:
No se observan defectos de llene en el árbol arterial pulmonar compatibles con trombos. Tronco de la arteria pulmonar de 20 mm de diámetro. Cámaras cardiacas de tamaño conservado, con relación VD/VI < 1. Grandes vasos mediastínicos de calibre conservado. Ateromatosis en el arco aórtico. No se observan linfonodos mediastínicos aumentados de tamaño. No se observa derrame pleural. Tráquea permeable. Atelectasia y condensación de aspecto cicatricial en ambos lóbulos superiores con bronquiectasias en el espesor de estas, mayor a izquierda, sin cambios significativos. Atelectasias subsegmentarias en ambos lóbulos inferiores y en la língula. Dos nódulos calcificados en LII sin cambios. No se observan otros nódulos mayores de 4mm. Leve enfisema centrobulillar, sin cambios. Esqueleto torácico sin lesiones traumáticas ni infiltrativas evidentes. Cambios post-quirúrgicos de ascenso gástrico a nivel torácico, con aparente modificación tubular de éste.

Impresión:
Examen sin evidencias de tromboembolismo pulmonar. Opacidades en ambos lóbulos superiores de aspecto fibrótico, posiblemente post actínicos, sin cambios significativos. Atelectasias subsegmentarias en ambos lóbulos inferiores y en la língula. Ateromatosis aortica.